INFORME DE TC DE TÓRAX
DESCRIPCIÓN DE HALLAZGOS: Tráquea y bronquios principales permeables. Pulmones parcialmente insuflados con fenómenos atelectásicos basales posteriores bilaterales sin evidencias de nódulos o masas. No observo adenopatías mediastínicas. Corazón y vasos del mediastino de calibre y trayecto normales. No hay derrame pleural n i pericárdico. No se demostró lesiones óseas sospechosas.
IMPRESIÓN: Sin evidencias de diseminación torácica.